TC de tórax
Hallazgos: Se logra adecuado contraste a nivel de arteria pulmonar y ramas segmentarias. A nivel de la arteria pulmonar derecha se observa imagen de trombo que ocluye casi en su totalidad el lumen, extendiéndose a las ramas interlobar, apical del LSD, lateral del lóbulo medio y la totalidad de las ramas segmentarias basales del lóbulo inferior ipsilateral. Además se observa defecto de llene a nivel de la arteria pulmonar izquierda, con extensión a las ramas lingular del LSI y segmentaria anteromedial del LII. Arteria pulmonar a nivel de la bifurcación de calibre aumentado, mide 33 mm. Cámaras cardiacas aumentadas de tamaño, con relación VD/VI mayor a 1. Árbol tráqueo-bronquial principal permeable. Múltiples focos de condensación de predominio periféricos en los lóbulos medio e inferior del pulmón derecho, en el segmento lingular del LSI y segmentos basales del lóbulo inferior izquierdo. Leve enfisema centrolobulillar y paraseptal en ambos lóbulos superiores. No se observa derrame pleural. No se observa linfonodos mediastínicos aumentados de tamaño. Lesiones líticas costales compatibles con patología de base.
Impresión diagnóstica: Tromboembolismo pulmonar bilateral con signos de sobrecarga ventricular y focos de condensación pulmonar compatibles con áreas de infarto o hemorragia.